TOMOGRAFÍA COMPUTADA DE TÓRAX
HALLAZGOS: Árbol tráqueo-bronquial principal permeable. Grandes vasos mediastínicos de trayecto y calibre normal. Pulmones bien insuflados, sin imágenes de condensación ni nódulos sospechosos, con pequeñas bandas atelectásicas subsegmentarias basales izquierdas. Derrame pleural laminar izquierdo. No se observa linfonodos mediastínicos aumentados de tamaño. Corazón de tamaño normal. Esqueleto toráxico sin lesiones evidentes.
IMPRESIÓN: Pequeñas bandas atelectásicas subsegmentarias basales izquierdas. Derrame pleural laminar izquierdo.